Informe de TC de tórax
Descripción de hallazgos: Árbol traqueo-bronquial principal permeable. No se observa focos de condensación. Pequeño nódulo de 3 mm en el segmento basal lateral del lóbulo inferior izquierdo (imagen 143). Nódulos calcificados derechos, benignos. Superficies pleurales y pericardio sin alteraciones. Corazón de tamaño normal. Calcificaciones en arterias coronarias. Grandes vasos mediastínicos de calibre conservado. Placas calcificadas en el origen de las arterias carótida común izquierda, subclavia izquierda y en aorta descendente. No observo adenopatías mediastínicas, hiliares ni axilares. Bocio multinodular con extensión intratorácica del lóbulo izquierdo. Esqueleto torácico sin lesiones óseas agresivas evidentes.
Impresión: Examen sin evidencias de diseminación torácica. Bocio multinodular intratorácico. Ateromatosis aortocoronaria.